TC de tórax

Descripción de hallazgos:
Árbol traqueo-bronquial principal permeable. Se observa focos de condensación. Nódulo de 3 mm en segmento apicoposterior del lóbulo superior izquierdo, de menor densidad y tamaño que en estudio previo. (imagen 117), Superficies pleurales y pericardio sin alteraciones. Corazón de tamaño normal. Grandes vasos mediastínicos de trayecto y calibre normal. No se observa adenopatías mediastínicas. Esqueleto torácico sin lesiones traumáticas ni destructivas.

Impresión diagnóstica:
Nódulo en el lóbulo superior izquierdo de menor tamaño que en estudio previo.